HALLAZGOS: Signos de lobectomía superior izquierda. Imágenes lineales en el lumen del bronquio fuente izquierdo, que pueden corresponder a material quirúrgico. No se observa focos de condensación. Leve enfisema paraseptal. Imagen quística periférica en el lóbulo superior derecho de 15 mm, sin cambios significativos. Nódulos en vidrio esmerilado bilaterales, de mayor tamaño que en examen previo. El nódulo del segmento posterior del lóbulo superior derecho mide 14 mm (medía 12 mm) y el del segmento superior del lóbulo inferior izquierdo mide 11 mm (medía 10 mm). No se observa derrame pleural. Grandes vasos mediastínicos permeables, con calcificaciones parietales aórticas y en troncos supraaórticos. Corazón de tamaño normal. Calcificaciones coronarias. Linfonodos mediastínicos de tamaño normal. Esqueleto torácico sin lesiones destructivas.
IMPRESIÓN: Nódulos pulmonares en vidrio esmerilado bilaterales de mayor tamaño que en examen de 2011. Ateromatosis aortocoronaria y de troncos supraaórticos.